TC de tórax
Antecedentes clínicos: Neuralgia intercostal izquierda.
Descripción de hallazgos: Tráquea y bronquios permeables. No se observan focos de condensación ni nódulos mayores de 5 mm. Superficies pleurales normales. Aorta torácica y arteria pulmonar de calibre conservado. Placas de calcio en el territorio coronario izquierdo. Corazón de tamaño normal. Linfonodos hiliares y mediastínicos sin alteraciones. Estructura ósea sin lesiones destructivas o infiltrativas. En la pared torácica no se observan procesos expansivos o colecciones. Aumento de densidad en el lumen vesicular que sugiere colelitiasis.
Impresión: Aterosclerosis coronaria.